Descripción de hallazgos:
Árbol traqueo-bronquial principal permeable. Los pequeños nódulos pulmonares sólidos que se controlan, todos menores de 4 mm, permanecen sin cambios. No han aparecido nuevos nódulos pulmonares. Se han resuelto las opacidades nodulares centrolobulillares con morfología en árbol en brote del lóbulo superior derecho. Leve enfisema pulmonar centroacinar y paraseptal, de predominio en lóbulos superiores, sin cambios significativos. No se observan focos de condensación. Grandes vasos mediastínicos de trayecto y calibre normales. Moderada ateromatosas mixtas en aorta y calcificaciones en vasos coronarios. Troncos supraaórticos de calibre normal, permeables, con algunas placas parietales calcificadas. Superficies pleurales y pericardio sin alteraciones. Corazón de tamaño normal. No se observan linfonodos mediastínicos ni hiliares mayores de 10 mm. Esqueleto torácico sin lesiones infiltrativas evidentes. Lesión hepática de 11 mm de aspecto quístico en segmento II y engrosamiento nodular suprarrenal izquierdo, que no ha variado de tamaño.

Impresión:
Control de nódulos pulmonares bilaterales, estables respecto a control previo y desde el 2014 según informe, lo que sugiere benignidad. Enfisema pulmonar leve. Ateromatosis aortocoronaria y de troncos supraaórticos. Nódulo suprarrenal izquierdo, sin cambios.